TC DE TÓRAX
DESCRIPCIÓN DE HALLAZGOS: La arteria pulmonar y sus ramas presentan adecuada opacificación tras la administración de medio de contraste. No se identifica defecto de llenado endoluminales en las ramas pulmonares principales. El tronco de la arteria pulmonar mide 22 mm de diámetro. La relación ventrículo derecho-izquierdo es menor a 1. Corazón de tamaño normal. No se identifica derrame pericárdico. No se observa linfonodos mediastínicos mayores de 10 mm de diámetro. Aorta de calibre conservado. Arteria subclavia derecha aberrante. Escasas placas ateromatosas calcificadas en las paredes aorticas. Bandas atelectásicas subsegmentarias en ambas bases pulmonares. No se identifica derrame pleural. Tiroides intratorácica con un nódulo en tercio inferior del lóbulo izquierdo de 18 mm de diámetro.
IMPRESIÓN: Examen negativo para TEP. Nódulo tiroideo izquierdo que se sugiere evaluar dirigidamente.